INFORME DE TC DE TÓRAX

HALLAZGOS:
Árbol traqueo bronquial principal permeable. No se observan imágenes de condensación. Pequeño nódulo en el segmento apical del lóbulo superior derecho de 4 mm de diámetro (imagen 47). Superficies pleurales y pericardio sin alteraciones. Corazón de tamaño normal. Grandes vasos mediastínicos de calibre y trayecto conservados. No se observan linfonodos mediastínicos aumentados de tamaño. Linfonodo hiliar izquierdo de 6 mm, inespecífico. Linfonodo calcificado axilar izquierdo, Tejido tímico en mediastino anterior. Pequeña imagen hipodensa de 1 mm en el LI de la glándula tiroides. Esqueleto torácico sin lesiones destructivas.

IMPRESIÓN:
Pequeño nódulo pulmonar del lóbulo superior derecho, de aspecto indeterminado.